Informe de TC de tórax

Hallazgos:
Insuflación pulmonar adecuada. Nódulo de 4mm de diámetro en el segmento basal posterior del lóbulo inferior derecho. Bandas atelectásicas en el segmento superior inferior derecho. Estructuras vasculares mediastínicas sin alteraciones, salvo algunas placas calcificadas en las paredes aórticas. No se observa linfonodos mediastínicos aumentados de tamaño. Cámaras cardiacas de tamaño normal. No se observa derrame pleural. Nódulo hipodenso de 13 mm de diámetro en el polo inferior del lóbulo tiroideo izquierdo. Imagen nodular de 2.2cm en región axilar izquierda , compatible con linfoadenopatia.

Impresión diagnóstica:
Pequeño nódulo pulmonar de naturaleza indeterminada. Nódulo tiroideo. Linfoadenopatía axilar izquierda.